Hallazgos:
Examen técnicamente adecuado, con buena opacificación de la arteria pulmonar y sus ramas. Defecto de llene central en rama subsegmentaria del segmento medial del lóbulo medio. Defecto de llene parcial de la rama arterial para el segmento lateral del lóbulo medio, que puede corresponder a trombo y menos probable a retardo en el llene del medio de contraste. Dilatación del tronco de la arteria pulmonar y sus ramas principales, mide hasta 37 mm de diámetro. Cámaras cardiacas de tamaño conservado, con relación VD/VI menor a 1. No se observa derrame pericárdico. Calcificación del anillo mitral y de arterias coronarias. Resto de los grandes vasos mediastínicos de calibre conservado. Calcificaciones parietales aórticas y en vasos supraaórticos. No se observan linfonodos mediastínicos aumentados de tamaño. Mínimo derrame pleural izquierdo, laminar. Árbol traqueo-bronquial principal permeable. Extensa panalización periférica, de predominio en los lóbulos inferiores, asociada algunas bandas parenquimatosas gruesas y bronquiectasias por tracción, de similar extensión que en examen previo, compatible con enfermedad pulmonar difusa. Acuñamiento del cuerpo vertebral L1, sin cambios. Cambios degenerativos dorsales. No se observa lesiones óseas destructivas. Pequeña hernia hiatal.

Impresión diagnóstica:
Signos de tromboembolismo pulmonar agudo subsegmentario derecho, sin signos sobrecarga ventricular. Signos de hipertensión pulmonar. Enfermedad pulmonar difusa fibrosante con patrón compatible con UIP. Resto sin cambios.